Tomografía computada de tórax

Hallazgos:
Tráquea y bronquios principales permeables. No se observa bronquiectasias. En ambos pulmones se observa algunos nódulos pequeños, no mayores de 3 a 4 mm de diámetro, sin variaciones con respecto a examen previo. En el lobulo medio se observa un nodulo poligonal de 5 mm de diámetro, de aspecto benigno, sin variaciones. Engrosamientos pleurales nodulares de aspecto inespecifico en la cisura pleural mayor a izquierda, sin variaciones. Tenues opacidades en vidrio esmerilado centrolobulillares en los lóbulos superiores, asociados a imágenes aisladas de enfisema centroacinar y paraseptal. No se observan linfonodos mediastínicos aumentados de tamaño. Grandes vasos de configuración y calibre normal. Corazón de tamaño conservado.